TC DE TÓRAX
HALLAZGOS: TEP subsegmentaria antiguo. Derrame pleural. HALLAZGOS: Examen técnicamente adecuado, con buena opacificación de la arteria pulmonar y sus ramas. Defecto de llene en segmento distal de la arteria interlobar para lóbulo inferior derecho que se extiende hacia el segmento basal posterior y que no ha variado significativamente comparar con examen de 25 de febrero de 2019 (TAC de abdomen y pelvis con contraste). Distal al defecto de llene no se aprecia representación del árbol arterial. Imagen de condensación masiforme en base pulmonar derecha, con oclusión de bronquios segmentarios y falta de representación de las ramas arteriales bronquiales para lóbulo inferior derecho. Tráquea y bronquios fuentes permeables. Extenso patrón micronodular bilateral de distribución aleatoria. Atelectasia del pulmón derecho, persistiendo sólo el lóbulo superior derecho insuflado. Se asocia a moderado hidroneumotórax ipsilateral y engrosamiento nodular de la pleura. Se ha retirado tubo de drenaje pleural derecho. Leve enfisema de las partes blandas de la pared torácica y región axilar derecha. Leve derrame pleural izquierdo, con bandas atelectásicas basales ipsilaterales. Tronco de la arteria pulmonar de 26 mm de diámetro. Cámaras cardiacas de tamaño conservado, con relación VD/VI < 1. Leve derrame pericárdico. Calcificaciones en vasos coronarios. Aorta torácica de calibre normal, con placas ateromatosas mixtas en el arco y porción descendente. Tronco vasculares supraaórticos elongados, con leves placas calcificadas. Pequeñas adenopatías prevasculares de hasta 7 mm, adenopatía paratraqueales derechas inferiores e hiliares bilaterales de hasta 12 mm. Lesión esclerótica con centro radiolúcido en cuerpo vertebral de T8.
IMPRESIÓN: Tromboembolismo pulmonar lobar inferior derecho ya conocido, sin cambios. No se han agregado nuevas imágenes sugerentes de tromboembolismo agudo. Masa pulmonar derecha de aspecto neoplásico, con hallazgos sugerentes de compromiso vascular y bronquial. Extenso patrón micronodular bilateral de distribución aleatoria, que dentro de las posibilidades se debe considerar diseminación hematógena neoplásica o sobreinfección (TBC milliar u hongos). Moderado hidroneumotórax derecho asociado engrosamiento nodular pleural, con atelectasia parcial del pulmón ipsilateral. Leve derrame pleural izquierdo y pericárdico. Adenopatías mediastínicas e hiliares bilaterales. Lesión esclerótica en cuerpo vertebral de T8 de naturaleza indeterminada. Ateromatosis aortocoronaria